HALLAZGOS: Se logra adecuado contraste a nivel de arteria pulmonar y ramas segmentarias. Defecto de llene sugerente de trombo, que compromete una rama subsegmentaria basal lateral del lóbulo inferior derecho. Arteria pulmonar a nivel de la bifurcación de calibre normal, mide 28mm. Cámaras cardiacas de tamaño normal, sin desviación de septo y con relación VD/VI menor a 1. Calcificaciones parietales en botón aortico y aorta descendente. Árbol tráqueo-bronquial principal permeable. Grandes vasos mediastínicos de trayecto y calibre normal. Pulmones bien insuflados, sin imágenes de condensación. Finas bandas atelectásicas en el lóbulo superior derecho. Nódulo sólido de 6 mm paracisural en el segmento lateral del LMD. No se observa derrame pleural. No se observa linfonodos mediastínicos aumentados de tamaño. Nódulo tiroídeo derecho de 6mm.
IMPRESIÓN: Pequeño defecto de llene sugerente de trombo subsegmentario. Nódulo sólido en el segmento medial del LMD, de naturaleza indeterminada. Nodulo tiroideo derecho que se sugiere estudiar en forma dirigida. Ateromatosis calcica aortica.